TC de tórax

Descripción de hallazgos:
Tráquea y bronquios principales permeables, sin presencia de secreciones. Pulmones sin imágenes de condensación ni nódulos. Atelectasia parcial del segmento lateral del lóbulo medio y basal bilateral. Escasas opacidades en vidrio esmerilado en el lóbulo superior derecho, inespecíficas. Derrame pleural bilateral leve con contenido de densidad líquida. No se identifica realce patológico de la pleura. Linfonodos mediastínicos menores a 10 mm. Linfonodos hiliares levemente aumentados de tamaño. Grandes vasos mediastínicos impresionan de trayecto normal. Los vasos supraaórticos y la aorta intratorácica impresiona de calibre normal, sin placas ni signos de disección. El tejido periaórtico impresiona sin engrosamientos ni cambios inflamatorios. El tronco de la arteria pulmonar mide 26 mm. Corazón de tamaño normal. Pericardio sin lesiones.

Impresión:
Atelectasias basales bilaterales Derrame pleural bilateral leve. En estudio actual no se evidencia cambios inflamatorios periaórticos intratorácicos.